TOMOGRAFÍA COMPUTADA DE TÓRAX

DESCRIPCIÓN DE HALLAZGOS:
Examen espirado y con artefacto de movimiento respiratorio. Leve ascenso del hemidiafragma izquierdo. Árbol traqueo-bronquial principal permeable. Tubo endotraqueal a 13 mm de la carina. Atelectasia casi completa de los lóbulos superiores, con mayor compromiso izquierdo, con calcificaciones y bronquiectasias cilíndricas difusas y en menor medida varicosas, con contenido aéreo. Algunas bronquiolectasias y cambios cicatriciales en el LM y segmentos basales posteriores de los lóbulos inferiores. Opacidades en vidrio esmerilado asociado a engrosamiento septal liso bilateral. No se observa nódulos sospechosos. Patrón en mosaico pulmonar derecho, con disminución del número de estructuras vasculares en las áreas hipodensas. Derrame pleural laminar izquierdo. Pericardio sin alteraciones. Corazón de tamaño normal. Grandes vasos mediastínicos de calibre y trayecto normales. Ateromatosis calcificada aórtica. Calcificaciones valvulares aórtica y del anillo mitral. No se observa linfonodos mediastínicos ni hiliares aumentados de tamaño. Esqueleto torácico sin lesiones destructivas ni infiltrativas evidentes. Catéter venoso yugular derecho con extremo distal en vena cava superior. Sonda gástrica con extremo distal en el antro.

IMPRESIÓN DIAGNÓSTICA:
Bronquiectasia y atelectasia cicatricial de los lóbulos superiores, de predominio izquierdo. Signos de congestión pulmonar. Derrame pleural laminar izquierdo. Signos de bronquiolitis constrictiva derecha. Tubo traqueal en posición baja. Ateromatosis aórtica.